TOMOGRAFÍA COMPUTADA DE TÓRAX
HALLAZGOS: Adquisición en espiración y artefacto de movimiento respiratorio y cardíaco, que disminuye la calidad de imagen. No se observa trombos en las ramas principales de la arteria pulmonar en estas condiciones. El tronco arterial pulmonar mide 29 mm. Corazón de tamaño conservado, no se observa derrame pericárdico. Aorta torácica permeable y de calibre normal. Líquido pleural laminar bilateral. Algunos linfonodos cervicales inferiores, retrotraqueal y prevasculares izquierdos aumentados de tamaño hasta 18 mm. Linfonodos en cadenas mamarias internas aumentados de tamaño hasta 9 mm. Sonda enteral avanzada a estómago. Catéter central derecho con extremo distal en vena cava superior. Vía aérea principal permeable, con secreciones en el lumen de la tráquea. Atelectasia de gran parte de los lóbulos inferiores y del lóbulo medio. No se observa condensaciones. Esqueleto sin lesiones de carácter agresivo.
IMPRESIÓN DIAGNÓSTICA: Sin evidencia tromboembolismo pulmonar. Atelectasia de lóbulos inferiores y lóbulo medio. Derrame pleural laminar bilateral. Adenopatías cervicales inferiores y mamarias internas bilaterales y prevasculares izquierdas.